Tomografía computada de tórax
Hallazgos: Se cuenta con examen de mayo de 2010 para comparar. HALLAZGOS: Traquea y bronquios principales permeables. Persisten sin cambios los nódulos pulmonares descritos en exámenes previos. No se observa focos de condensación. Ha aparecido un foco de atenuación en vidrio esmerilado en el segmento basal posterior del lobulo inferior derecho, en el segmento lingular inferior y en el segmento basal anteromedial del lobulo inferior izquierdo. Corazón de tamaño normal. No se identifica derrame pericárdico. Aorta de calibre normal. Persiste sin cambios el aumento del tejido tímico ubicado en mediastino anterior. No se identifica linfonodos mediastínicos mayores de 10 mm de diámetro. No se observa derrame pleural.
Impresión: Nódulos pulmonares bilaterales de naturaleza indeterminada, sin cambios respecto a examen previo. Aumento del tejido tímico de probable origen hiperplásico sin cambios. Focos de atenuación en vidrio esmerilado en los segmentos mencionados.